TC de tórax
Descripción de hallazgos: Árbol traqueo-bronquial principal permeable. Pulmones sin imágenes de condensación ni nódulos sospechosos, con pequeñas bandas atelectásicas subsegmentarias en língula y lóbulo inferior izquierdo. Superficies pleurales y pericardio sin alteraciones. Corazón de tamaño normal. Grandes vasos mediastínicos de trayecto y calibre normales. El tronco de la arteria pulmonar mide 20mm. En este estudio no se observa trombos venosos. Catéter venoso central derecho con extremo en vena cava superior. No se observan linfonodos mediastínicos aumentados de tamaño. Linfonodos axilares bilaterales de hasta 15mm a izquierda. Esqueleto torácico sin lesiones de aspecto agresivo. Catéter de derivación con trayecto subcutáneo en hemitórax derecho.
Impresión: Adenopatías axilares de aspecto inespecífico.